TC de tórax

Descripción de hallazgos:
Árbol traqueo-bronquial principal permeable, con algunas imágenes de secreción en la tráquea y bronquio fuente derecho. No se identifican nódulos sospechosos. Retículo subpleural de ambos lóbulos inferiores, asociado aatelectasaias en las bases pulmonares Mínimo derrame pleural laminar a izquierda. Pericardio sin alteraciones. Corazón de tamaño normal. Grandes vasos mediastínicos de trayecto y calibre normales. No se observan linfonodos mediastínicos aumentados de tamaño. Esqueleto torácico sin lesiones.

Impresión:
Atelectasias subsegmentarias bibasales. Mínimo derrame pleural izquierdo.